Tomografía computada de tórax

Hallazgos:
Válvula aórtica tricúspide, de velos levemente engrosados y con calcificación leve. Diámetros de la raíz aórtica: Anillo: 26 mm. Senos de Valsalva: 43 mm. Unión sino-tubular: 40 mm. Dilatación difusa de la porción tubular de la aorta ascendente, la cual alcanza un diámetro de 45 mm medido a nivel de la arteria pulmonar. Hay leve ateroma no calcificado en el segmento más distal de la aorta ascendente. Arco aórtico de calibre normal, sin calcificación significativa. Como variante presenta origen independiente de la vertebral izquierda, porción valorable del tronco supraaórtico permeable. Aorta descendente con leve ateromatosis no calcificada, mantiene calibre normal. Origen convencional de las arterias coronarias las cuales se muestran permeables en sus segmentos proximales. Corazón de tamaño normal. No observo derrame ni calcificación del pericardio. Tráquea y bronquios principales permeables. Pulmones de volumen y arquitectura normal con bandas atelectásicas en ambas bases pulmonares mayor a derecha. No se demostró lesiones óseas sospechosas.

Impresión diagnóstica:
Dilatación de la aorta ascendente con diámetro máximo de 45 mm en el segmento tubular. También hay dilatación de la raíz aórtica especialmente a nivel de los senos de Valsalva. Discreta esclerosis valvular aórtica. Leve ateromatosis no calcificada del arco y segmento descendente de la aorta torácica.